Hallazgos: Vía aérea principal permeable. Traqueostomía, bien posicionada, con secreciones en el lumen de la tráquea. No se observa condensaciones ni nódulos sospechosos. Atelectasias bibasales. Leve derrame pleural bilateral, mayor a izquierda, similar en examen previo. Se ha resuelto el trombo de la vena braquiocefálica izquierdas. Disminución de calibre de la vena yugular interna derecha, es compatible con secuelas de trombosis. Dilatación del tronco arteria pulmonar, mide 32 mm. Restantes vasos mediastínicos permeables. Algunas calcificaciones parietales aórticas. Corazón con discreto aumento de tamaño de las cámaras derechas. No se observa derrame pericárdico. Dilatación de las venas del sistema ácigos - hemiácigos, hallazgo conocido. Sonda enteral avanzada a abdomen. Catéter subclavio derecho con extremo distal en en vena cava superior. Secuela traumática del quinto y sexto arco costales anteriores derechos. Alambres de esternotomía continuos.
Impresión: Leve derrame pleural bilateral, estable. Atelectasias bibasales. Dilatación de arteria pulmonar.